INFORME DE TC DE TÓRAX
HALLAZGOS: Contraste adecuado de la arteria pulmonar y sus ramas. Defectos de llenado centrales en las ramas segmentarias del lóbulo superior derecho y basales anterior y posterior del lóbulo inferior derecho, compatibles con trombos. Tronco arterial pulmonar de calibre normal, mide 24 mm. Corazón impresiona de tamaño conservado. Calcificaciones en el anillo mitral y de arterias coronarias. No se observa derrame pericárdico. Aorta de calibre normal, con calcificaciones parietales. Tiroides aumentada de tamaño, con nódulos bilaterales. No se observa adenopatías. Vía aérea principal permeable. Engrosamiento bronquial difuso, mayor en las bases, con impactaciones mucosas de la vía aérea distal. Foco de condensación que compromete gran parte del lóbulo inferior derecho, marginado por vidrio esmerilado y algunas densidades centrolobulillares pequeñas. Opacidad nodular periférica de 11 mm sólida en el segmento apical del lóbulo superior derecho. Lesión masiforme redondeada con calcificaciones densas mediastínica y pulmonar basal medial derecha, de límites no precisables, contacta la vena pulmonar inferior derecha, que se encuentra permeable. Sin lesiones óseas de carácter agresivo. Hipercifosis dorsal. Esófago medio y proximal con contenido de retención.
IMPRESIÓN: Tromboembolismo pulmonar agudo segmentario derecho, sin signos de sobrecarga ventricular derecha. Foco condensación del lóbulo inferior derecho. Lesión masiforme calcificada pulmonar y mediastínica basal derecha, que puede ser de origen neoplásico, no es posible precisar en este estudio si es de origen esofágico o pulmonar. Nódulo pulmonar apical derecho de naturaleza indeterminada. Ateromatosis aortocoronaria.